TC de tórax
Descripción de hallazgos: Árbol traqueo-bronquial principal permeable. No se observa focos de condensación. Nódulo sólido bien definido de 12 mm (volumen estimado por método semi automático 1,17 ml) en segmento superior del lóbulo inferior izquierdo, sin cambios respecto a estudio previo. No se observan otros nódulos sospechosos. Superficie pleural y pericardio sin alteraciones. Corazón de tamaño normal. Grandes vasos mediastínicos de trayecto y calibre conservado. No se observan linfonodos mediastínicos mayores de 10 mm. Esqueleto torácico sin lesiones óseas traumáticas ni destructivas evidentes.
Impresión: Control nódulo sólido en el lóbulo inferior izquierdo sin variaciones respecto a estudio de septiembre de 2018. Pudiera ser de utilidad complementar estudio con PET CT.